Tomografía computada de tórax
Hallazgos: Ha regresado el derrame pleural derecho y engrosamiento pleural que se observaba previamente. Actualmente solo se visualiza un leve engrosamiento pleural irregular de predominio basal, sin nódulos. La pleura mediastínica se observa normal, y previamente se encontraba moderadamente engrosada. Cambios quirúrgicos en la base del hemitórax derecho. En el hemitórax izquierdo no se observa derrame pleural ni engrosamientos. Parénquima pulmonar sin focos de condensación ni nódulos. Patrón lineal reticular subpleural bilateral, leve, asociado a pequeñas calcificaciones puntiformes periféricas que se observaban también en el parénquima del estudio previo. Grandes vasos mediastínicos y corazón sin variaciones. Aterosclerosis aórtica y coronaria. Corazón de tamaño normal. Ha disminuido el derrame pericárdico. Han disminuido levemente de tamaño las adenopatías mediastínicas p.ej. una de ellas paratraqueal que medía 13 mm actualmente mide 11 en el mismo eje. No se observa aparición de otros ganglios en mediastino. No hay adenopatías cervicales, supraclaviculares y/o axilares. Fracturas costales consolidadas. No se identifican lesiones óseas destructivas. Engrosamiento de la glándula suprarrenal izquierda, sin variaciones.
Impresión: Regresión del derrame pleural derecho y gran parte del engrosamiento pleural presente en estudio anterior. Leve engrosamiento pleural basal derecho. Leve disminución de tamaño de las adenopatías mediastínicas.